TC de tórax
Descripción de hallazgos: Se logra adecuado contraste a nivel de arteria pulmonar y ramas segmentarias. No se observan defectos de llene sugerentes de trombos. Arteria pulmonar a nivel de la bifurcación de calibre normal, mide 20 mm. Electrodo de marcapaso a nivel subendocárdico del ventrículo derecho. Dilatación biauricular, mayor a derecha. No se observa desviación del septo interventricular, con relación VD/VI menor a 1. No se observan imágenes sugerentes de trombos en cavidades derechas. Calcificaciones de arterias coronarias. Aorta de calibre conservado, con placas de ateroma calcificadas. No se observan imágenes de condensación ni nódulos pulmonares. No se observa derrame pleural ni pericárdico. No se observa linfonodos mediastínicos, hiliares ni parietales aumentados de tamaño.
Impresión: Examen sin evidencia de tromboembolismo pulmonar. Dilatación biauricular. Ateromatosis aortocoronaria.